Tomografía computada de tórax
Antecedentes: Muerte súbita recuperada del 29 de diciembre de 2020.
Hallazgos: Se obtiene adecuada opacificación de la arteria pulmonar y sus ramas principales, identificando defectos de llene central en ramas del segmento anterior del lóbulo superior izquierdo, compatibles con trombos. Corazón de tamaño conservado, con adecuada relación de las cámaras ventriculares. Tronco de la arteria pulmonar de calibre normal, mide 25 mm. Calcificaciones coronarias. Aorta torácica de calibre normal, con finas calcificaciones en el arco. Moderado derrame pleural derecho y leve hidroneumotórax izquierdo, con densidad líquida. Tubo de drenaje pleural izquierdo con extremo distal en la base. Imagen de consolidación completa de lóbulos inferiores y parcial del lóbulo medio y del lóbulo superior derecho, posiblemente atelectásicas. Algunas pequeñas opacidades nodulares y vidrio esmerilado en el segmento apicoposterior del lóbulo superior derecho y otras densidades mal definidas en vidrio esmerilado en lóbulo medio. Tubo traqueal a 58 mm de la carina. Pulmones poco insuflados, con tráquea y bronquios principales permeables, de calibre normal. Oclusión de los bronquios para el lóbulo inferior derecho y sus ramas segmentarias. Linfonodos mediastínicos de tamaño normal. Pequeña colección con densidad hemática en mediastino anterior y pericardio (86 UH). Cabios de aspecto edematoso en pared torácica pre esternal y leve enfisema subcutáneo de la pared toracoabdominal, región cervical y axilar izquierdas. Fracturas de aspecto reciente de arcos costales anteriores bilaterales, sin desplazamiento significativo ni cabalgadas. Sonda enteral avanzada al abdomen. Vía venosa yugular derecha con extremo distal en vena cava superior.
Impresión: Tromboembolismo pulmonar agudo segmentario del lóbulo superior izquierdo, sin signos de sobrecarga ventricular derecha. Leve hemopericardio y fracturas de arcos costales anteriores bilaterales de aspecto agudo. Considerar en contexto de procedimiento de reanimación. Leve hidroneumotórax izquierdo y moderado derrame pleural derecho. Consolidación de aspecto atelectásico de lóbulos inferiores y parcial del lóbulo medio y lóbulo superior derecho. Algunas opacidades en vidrio esmerilado y otras nodulares mal definidas, que podrían corresponder a un origen contuso o congestivo. Ateromatosis aórtica y de vasos coronarios.